TOMOGRAFÍA COMPUTADA DE TÓRAX

DESCRIPCIÓN DE HALLAZGOS:
Vía aérea principal permeable. No identifico focos de condensación. Atelectasias subsegmentarias en el segmento basales posteriores y en língula. Pequeño nódulo sólido de 4 mm en segmento apicoposterior del LSI, indeterminado (imagen 187). Trazas de enfisema pulmonar centroacinar. Derrame pleural izquierdo de leve cuantía, sin signos de loculación. Corazón aumentado de tamaño a expensas de la aurícula derecha. Sin derrame pericárdico. Grandes vasos mediastínicos de trayecto y calibre normales. No se observan adenopatías mediastínicas. Esqueleto torácico sin lesiones de aspecto agresivo. Tiroides aumentada de tamaño, con múltiples nódulos bilaterales de hasta 13 mm.

IMPRESIÓN DIAGNÓSTICA:
Atelectasias subsegmentarias en los segmentos basales de ambos lóbulos inferiores y en língula. Derrame pleural izquierdo de leve cuantía. Pequeño nódulo sólido en lóbulo superior izquierdo, indeterminado. Trazas de enfisema pulmonar centroacinar. Cardiomegalia leve a expensas de la aurícula derecha. Bocio multinodular, se sugiere estudio diferido con ecografía.